TC de tórax
Hallazgos: Pulmones hipoinsuflados con artefactos de movimiento que degrada la calidad de la imagen. Árbol traqueo-bronquial principal permeable. No se observan sin imágenes de condensación ni nódulos sospechosos evidentes. Bandas atelectásicas subsegmentarias de los lóbulos inferiores. No se identifica derrame pleural ni neumotórax. Corazón de tamaño normal, sin derrame pericárdico. Calcificaciones coronarias y del plano valvular aórtico. Grandes vasos mediastínicos de trayecto y calibre normales. Ateromatosis aórtica y de vasos supraaórticos. No se observan linfonodos mediastínicos, hiliares ni axilares aumentados de tamaño Esqueleto torácico sin lesiones infiltrativas evidentes. Fracturas consolidadas de las costillas 6 y 7 izquierdas. Aumento del tamaño tiroideo con lesiones nodulares a derecha y calcificaciones gruesas.
Impresión: Bocio tiroideo multinodular. Ateromatosis aórtica, supraaórtica y coronaria. Degeneración cálcica de la válvula aórtica.